Tomografía computada de tórax
Hallazgos: Árbol tráqueo-bronquial principal permeable. Pulmones sin imágenes de condensación ni nódulos sospechosos. Nódulo calcificado menor de 2 mm en el segmento anterior del lóbulo superior izquierdo. Atelectasia subsegmentaria basal lateral en el lóbulo inferior izquierdo. No se observa derrame pleural. No se observa linfonodos mediastínicos aumentados de tamaño. Corazón de tamaño normal. Grandes vasos mediastínicos de trayecto y calibre normal. Calcificaciones en la aorta y en troncos arteriales supraaórticos. Espondilosis en columna torácica. Colelitiasis.
Impresión diagnóstica: Ateromatosis aórtica y en troncos arteriales supraaórticos. Atelectasia subsegmentaria en el lóbulo inferior izquierdo.